TC de tórax
Hallazgos: Vía aérea principal central permeable. Múltiples opacidades nodulares peribroncovasculares con halo en vidrio esmerilado (Signo de Halo), de predominio en el tercio medio y superior de ambos campos pulmonares. Moderado derrame pleural bilateral simétrico asociado a atelectasias pasivas adyacentes. No se aprecia neumotórax. Extensas adenopatías mediastínicas e hiliares bilaterales, las cuales se aprecian conglomeradas y constituyen una masa que envuelve las estructuras broncovasculares. Superficie pericárdica sin alteraciones. Corazón de tamaño normal. Grandes vasos mediastínicos de trayecto y calibre normales. Esqueleto óseo torácico sin lesiones destructivas. Cambios degenerativos de la columna dorsal. Múltiples adenopatías axilares y cervicales bilaterales, de hasta 37 mm en la región axilar izquierda.
Impresión: Múltiples opacidades nodulares pulmonares bilaterales asociada a extenso conglomerado de adenopatías mediastínicas, hiliares, axilares y cervicales inferiores, sugerentes de síndrome linfoproliferativo conocido. Ante clínica infecciosa, considerar en el diagnóstico diferencial del compromiso pulmonar una aspergilosis invasiva Moderado derrame pleural bilateral.